INFORME DE TC DE TÓRAX

HALLAZGOS:
Corazón aumentado levemente de tamaño. El VI en diástole de diámetro de 51 mm. Hipertrofia ventricular izquierda difusa con una masa de 281 g. Aurícula aumentada de volumen, particularmente la aurícula izquierda con un área de sección de 32 cm² en la sístole. La fracción de eyección es de 44% Placas de ateroma en las arterias coronarias en los tres territorios. Llama la atención un ovillo vascular que se relaciona con arteria DA e íntimamente con la arteria pulmonar, que sugiere una fístula a este nivel. El tronco de la arteria pulmonar levemente aumentada de calibre, mide 30 mm. Arteria segmentaria de calibre conservado. Tráquea y bronquios permeables. Leve dilatación bronquial cilíndrica en segmentos basales de los lóbulos inferiores, sin cambios inflamatorios. No se focos de condensación o nódulos mayores de 3 mm. El mediastino anterior persiste un nódulo sólido de contorno bien definido homogéneo, de leve mayor tamaño pero en estudio anterior. No se observan adenopatías hiliares o mediastínicas. Estructura ósea sin lesiones destructivas o infiltrativas.

IMPRESIÓN:
Cardiomegalia leve. Hipertrofia ventricular izquierda. Leve aumento de calibre de la arteria pulmonar. Aterosclerosis coronaria de los tres territorios. Posible fístula coronaria pequeña a la arteria pulmonar. Bronquiectasias basales leves. Nódulo del mediastino anterior de leve mayor tamaño que en estudio previo, posiblemente un timoma.